TC de tórax
Descripción de hallazgos: Engrosamiento difuso de septos interlobulillares, con focos de condensación en língula y lóbulo inferior izquierdo, asocidado a engrosamiento pleural irregular y difuso a izquierda, que impresiona tener continuidad con focos de condensación pulmonares. Hallazgos sin variaciones respecto a examen previo. Áreas de vidrio esmerilado en segmento apical del LSD, sin cambios. No se observa derrame pleural. Aumento de la densidad de tejido adiposo mediastínico. Leve cantidad de líquido pericárdico. Corazón de tamaño normal. Vasos mediastínicos de calibre conservado. Calcificaciones parietales aórticas. Linfonodos yuxtafrénicos derechos y axilares de hasta 10 mm. No observo adenopatías mediastínicas. Nódulos de hasta 11 mm en tejido subcutáneo de pared torácica anterior, presentes en estudio previo. Nódulo mamario derecho de 10 mm sin cambios. Nódulo tiroideo izquierdo de 20 mm. Cuerpo vertebral T8 con área lítica y esclerótica que no era evidente en estudio anterior.
Impresión: Signos de linfangitis carcinomatosa bilateral, asociado a engrosamiento pleural izquierdo y signos de infiltración pericárdica y mediastínica, sin cambios respecto a examen previo. Adenopatías parietales sin cambios. Nódulos mamario derecho, tiroideo izquierdo y de la pared torácica sin cambios. Lesión focal ósea en T8 con aspecto de implante secundario.